Informe de TC de tórax
Hallazgos: Tráquea y bronquios permeables. Leve engrosamiento bronquial bilateral. Persisten los nódulos pulmonares visualizados previamente, uno de ellos paracisural derecho de 5 mm, dos con atenuación en vidrio esmerilado en el pulmón izquierdo, y un nódulo sólido basal izquierdo. Ha aparecido una opacidad nodular mal definida con atenuación en vidrio esmerilado en el lóbulo superior derecho de 7 mm. No se observan focos de condensación. Superficies pleurales normales, sin derrame. Aorta torácica y arteria pulmonar de calibre conservado. Corazón de tamaño normal. No se observan adenopatías hiliares o mediastínicas. Fractura costal izquierda con signos de consolidación.
Impresión: Nódulos pulmonares descritos previamente sin cambios de tamaño o morfología. Aparición de opacidad con atenuación en vidrio esmerilado en el lóbulo superior derecho inespecífica. Posiblemente corresponden a lesiones inflamatorias. Por seguridad se sugiere considerar mantener en control.